TOMOGRAFÍA COMPUTADA DE TÓRAX
HALLAZGOS: Vía aérea principal permeable. No se observa imagen de condensación. No se observa derrame pleural ni neumotórax. Grandes vasos mediastínicos de trayecto y calibre normales. Corazón de tamaño normal. Linfonodos mediastínicos e hiliares de tamaño normal.
IMPRESIÓN DIAGNÓSTICA: Examen sin evidencias de diseminación intratorácica de enfermedad de base.